Hallazgos:
Árbol traqueo-bronquial principal permeable. No se identifica focos de condensación ni nódulos sospechosos. Trazas de enfisema pulmonar centrolobulillar, similar a estudio previo. Quiste aéreo de pared fina de 16 mm en el segmento basal posterior del LID, sin cambios. Bandas atelectásicas bibasales. Superficies pleurales y pericardio sin alteraciones. Corazón de tamaño normal. Pequeñas calcificaciones en arteria circunfleja. Grandes vasos mediastínicos de trayecto y calibre normales. Leve cantidad placas ateromatosas mixtas en el arco aórtico. No se observan linfonodos mediastínicos aumentados de tamaño. Esqueleto torácico sin lesiones traumáticas ni infiltrativas evidentes. Cambios degenerativos en columna dorsal.

Impresión:
Leve enfisema pulmonar, sin cambios. Ateromatosis aórtica y de vasos coronarios.